Tomografía computada de tórax

Descripción de hallazgos:
Examen técnicamente adecuado, con buena opacificación de la arteria pulmonar y sus ramas. No se observan defectos de llene en el árbol arterial pulmonar compatibles con trombos. Tronco de la arteria pulmonar de 23 mm de diámetro. Cámaras cardiacas de tamaño conservado, con relación VD/VI < 1. Grandes vasos mediastínicos sin alteraciones. Leve ateromatosis aórtica parcialmente calcificada. No se observan linfonodos mediastínicos aumentados de tamaño. Superficies pleurales y pericardio sin alteraciones. Vía aérea principal permeable. No se observan imágenes de condensación ni nódulos pulmonares sospechosos. Esqueleto torácico sin lesiones infiltrativas. Cambios degenerativos multisegmentarios de la columna dorsal. Pequeños defectos de fusión en ambos hemidiafragmas hacia su aspecto posterior, con contenido adiposo y sin signos de complicación.

Impresión:
Examen sin evidencias de tromboembolismo pulmonar. Leve ateromatosis aórtica